TC de tórax
Descripción de hallazgos: Tráquea y bronquios principales permeables. No se observan imágenes de condensación. Nódulo calcificado de 5 mm en lóbulo medio, benigno. No se observan nódulos sospechosos. Imagen quística de 7 mm en el lóbulo medio, posiblemente quiste enfisematoso. No se observa derrame pleural. Linfonodos mediastínicos menores de 10 mm. Linfonodos hiliares bilaterales de hasta 9 mm a derecha. Corazón de tamaño normal. Pericardio sin lesiones. Grandes vasos mediastínicos de trayecto y calibre conservado. Placas ateromatosas calcificadas aorto-coronarias. No se observan lesiones óseas destructivas.
Impresión diagnóstica: Adenopatías hiliares, inespecíficas. Ateromatosis aorto-coronaria.